Hallazgos: Vía aérea central permeable. No se observan focos de condensación ni nódulos sospechosos. Superficies pleurales sin alteraciones. Aumento de tamaño de la aurícula izquierda. Pericardio fino, sin derrame ni adherencias a la pared anterior del tórax. El pericardio contacta parcialmente el aspecto posterior del cuerpo esternal. Calcificaciones en el plano valvular mitral, con score de calcio de 1654 UA. Aorta de calibre normal en todos sus segmentos. Placas de ateroma cálcicas en arco aórtico y origen del tronco braquiocefálico derecho. No se identifican placas cálcicas en aorta ascendente. Troncos supraaórticos de origen convencional, con algunas calcificaciones en el origen de la subclavia derecha. No se observa adenopatías mediastínicas. Tampoco se identifican lesiones óseas de aspecto agresivo. Nódulo suprarrenal izquierdo de 18 x 24 mm, con densidad adiposa y pequeña calcificación.
Impresión: Esclerosis valvular mitral con score de calcio de 1654 UA. Aumento de tamaño de la aurícula izquierda. Ateromatosis aórtica y de troncos supraaórticos, sin calcificaciones en aorta ascendente. Nódulo suprarrenal izquierdo, de aspecto no agresivo.